TC de tórax

Hallazgos:
Examen técnicamente adecuado, con buena opacificación de la arteria pulmonar y sus ramas. En este control, no se identifica la trombosis parcial de la rama principal derecha visualizada en estudio previo, pero persisten pequeños trombos lineales en la rama para el segmento apical del lóbulo superior derecho. Tronco de arteria pulmonar de calibre normal, mide 25 mm. Cámaras cardiacas de tamaño conservado, con relación VD/VI < 1. No se observa derrame pericárdico. El trombo arterial del arco aórtico actualmente se observa completamente adherido a la pared, sin bordes libres flotantes al lumen, con un espesor máximo de 5 mm, asociado a una pequeña calcificación parietal adyacente. No se observan linfonodos mediastínicos ni axilares aumentados de tamaño. No se identifica derrame pleural ni neumotórax. Árbol tráqueo-bronquial principal permeable. No se observan focos de condensación ni nódulos sospechosos. Bandas atelectásicas subsegmentarias basales izquierdas. Esqueleto torácico sin lesiones agresivos ni traumáticas. Costilla cervical izquierda.

Impresión:
Tromboembolismo pulmonar residual segmentario apical del lóbulo superior derecho. Significativa disminución de tamaño del trombo del arco aórtico, actualmente adherido a la pared.